Tomografía computada de tórax

Antecedentes clínicos:
Disnea. Hernia de Bochdalek.

Hallazgos:
En el hemitórax izquierdo se observa una hernia diafragmática posterior que determina ascenso de estructuras intraabdominales, particularmente en el estómago, colon, páncreas, el bazo y tejido adiposo. Esta hernia ocupa la mayor parte del hemitórax izquierdo y determina atelectasia compresiva del lóbulo inferior y parte del lóbulo superior. El mediastino se observa levemente desplazado a derecha. No se observan focos de condensación o nódulos mayores de 5 mm. Superficies pleurales sin engrosamientos o derrame. Aorta torácica y arteria pulmonar de calibre conservado. Corazón de tamaño normal. No se observan adenopatías mediastínicas o hiliares. Estructura ósea sin lesiones destructivas o infiltrativas.

Impresión:
Gran hernia diafragmática posterior izquierda que ocupa la mayor parte del hemitórax de este lado, determina atelectasia pasiva pulmonar y leve desviación del mediastino.